TC de tórax

Descripción de hallazgos:
Prótesis metálica valvular mitral. Tráquea y bronquios principales permeables. Secreciones secreciones traqueales e imágenes de impactación mucosa de la vía aérea distal. Engrosamiento bronquial difuso bilateral. No se identifican imágenes de condensación. Diminución de volumen y atelectasia parcial del lóbulo inferior izquierdo. Enfisema centroacinar confluente, mayor en lóbulos superiores, donde se aprecia distorsión de la arquitectura pulmonar y algunas áreas con menor representación vascular hacia las regiones apicales. Leve compromiso paraseptal. Pequeños nódulos pulmonares bilaterales de hasta 5mm, algunos subpleurales, a modo de ejemplo en lóbulo superior izquierdo (imagen 40), en lóbulo inferior derecho (imágenes 239, 248, 267, 279 ) subpleurales derechos (imágenes 33 y 58) e izquierdos (imagen 35 y 40). Opacidad nodular en vidrio esmerilado del segmento basal lateral del lóbulo inferior izquierdo de 4 mm (imagen 224). Quiste de aspecto enfisematoso de 20 mm en el lóbulo inferior derecho, de pared fina. Corazón marcadamente aumentado de tamaño a expensas de cavidades izquierdas, particularmente de la aurícula. Extensas calcificaciones en vasos coronarios. Aorta torácica elongada, con leve dilatación de su porción ascendente de hasta 44 mm y placas parietales calcificadas en todos sus segmentos. Tronco vasculares supraaórticos de origen convencional, con calcificaciones parietales. Tronco la arteria pulmonar levemente dilatada, mide 31 mm. Pericardio fino, sin derrame. Superficies pleurales sin alteraciones. No identifico linfonodos mediastínicos mayores 10 mm. Lesión esclerótica inespecífica en arco costal posterior de la 10ª costilla derecha. Cambios degenerativos en columna dorsal. Suturas de esternotomía en línea media, continuas. Dispositivo marcapaso en región pectoral izquierda, con electrodo en región apical ventricular derecha. Cálculos calcificados en vesícula biliar. En segmentos visibles del riñón derecho se identifica una imagen de aspecto quístico con calcificación de su pared.

Impresión:
Prótesis metálica valvular mitral. Extenso enfisema pulmonar y algunos signos de bronquiolitis constrictiva. Pequeños nódulos pulmonares sólidos y uno subsólido, de naturaleza indeterminada. Cambios de aspecto inflamatorio de la vía aérea. Cardiomegalia, el dilatación de cavidades izquierdas. Dilatación de la aorta ascendente, ateromatosis aortocoronaria y de vasos supraaórticos. Leve dilatación del tronco la arteria pulmonar. Colelitiasis.